TC de tórax

Hallazgos:
Tráquea y bronquios principales permeables. Discreto engrosamiento bronquial. Escasas secreciones traqueobronquiales, con algunas imágenes de tapones mucosos en bronquios subsegmentarios del lóbulo medio y língula, y en menor medida en bronquios subsegmentarios de ambos lóbulos inferiores. Atelectasias subsegmentarias en lóbulo medio, língula y lóbulo inferior izquierdo. No se observan imágenes de condensación ni lesiones nodulares pulmonares sospechosas. Superficies pleurales y pericardio sin alteraciones. Corazón de tamaño normal. Grandes vasos mediastínicos de calibre y trayecto conservados. Tenues placas parietales calcificadas en aorta torácica descendente. No se identifican adenopatías en mediastino. Glándula tiroides de estructura heterogénea, con pequeñas imágenes hipodensas en su espesor. No identifico lesiones óseas destructivas. Leves cambios degenerativos de la columna dorsal.

Impresión:
Leves cambios de aspecto inflamatorio de la vía aérea pequeña, con algunas imágenes de tapones mucosos. Leve ateromatosis aórtica. Glándula tiroides de estructura heterogénea, que puede ser mejor evaluada con ecotomografía.